Hallazgos: Insuflación pulmonar adecuada. Pequeño nódulo calcificado periférico en el segmento apicoposterior del lóbulo superior izquierdo de 2 a 3 mm de diámetro. Variante anatómica en el lóbulo superior derecho (cisura accesoria de la vena ácigos). Las estructuras vasculares mediastínicas no presentan alteraciones. No se observa linfonodos mediastínicos aumentados de tamaño. Cámaras cardíacas de tamaño normal. No se observa derrame pleural.
Impresión: Pequeño nódulo calcificado de aspecto benigno en el pulmón izquierdo.